Informe de TC de tórax
Descripción de hallazgos: Pulmones muy hipoinsuflados y con artefacto de movimiento que limita la interpretación del examen. En éstas condiciones: Vía aérea central permeable. Vidrio esmerilado de predominio peribroncovascular en todos los lóbulos pulmonares asociado a atelectasias subsegmentarias, de aspecto hipoventilatorio. No se observan focos de condensación ni nódulos pulmonares sospechosos evidentes. Banda parenquimatosa en segmento apical derecho de aspecto secuelar. Derrame pleural laminar bilateral. Corazón de tamaño normal. Leve derrame pericárdico, con bolsillo anterior de hasta 11 mm de grosor. Grandes vasos mediastínicos centilitro y calibre normales, permeables. Catéter venoso central de inserción periférica izquierdo con extremo en vena cava superior. Sonda enteral con extremo distal infradiafragmático. No se observan adenopatías mediastínicas ni axilares. Fractura conminuta del tercio medio de la clavícula derecha con los refuerzo callo óseo, reflejando consolidación parcial. Costillas cervicales bilaterales, a derecha parcialmente fusionada con el primer arco costal derecho. Disminución de altura del cuerpo vertebral de T12 y L1 con imágenes erosivas en la plataforma superior, conocidos.
Impresión: Examen técnicamente limitado, en éstas condiciones sin evidencia de diseminación hematógena al parénquima pulmonar. Banda parenquimatosa de aspecto fibrocicatricial apical derecha. Derrame pleural bilateral laminar. Leve derrame pericárdico.